TOMOGRAFÍA COMPUTADA DE TÓRAX

HALLAZGOS:
Árbol traqueo-bronquial principal permeable. Múltiples focos de condensación en el segmento posterior del lóbulo superior derecho y lateral del lóbulo medio, a demás de otro foco en la língula. También ha aparecido una imagen nodular redondeada, de borde espiculado rodeada de opacidad en vidrio esmerilado del segmento posterior del lóbulo inferior izquierdo. Además de algunos nódulos bilaterales, todos menores de 4 mm. Persisten bronquiectasias cilíndricas en lóbulo medio y ambos lóbulos superiores, con impactación mucosa de bronquios subsegmentarios. Algunos focos de relleno alveolar en segmento medial del lóbulo medio. Pequeñas atelectasias subsegmentaria bibasales. Superficies pleurales y pericardio sin alteraciones. Corazón de tamaño normal. Grandes vasos mediastínicos de trayecto y calibre normales. Algunas placas parietales calcificadas en arco aórtico. No se observan linfonodos mediastínicos aumentados de tamaño. Esqueleto torácico sin lesiones destructivas.

IMPRESIÓN:
Múltiples focos de condensación bilaterales de la origen inflamatorio infeccioso Imagen nodular del lóbulo inferior izquierdo, controlar una vez resuelto el cuadro agudo. Bronquiectasias bilaterales sin cambios. Pequeños nódulos pulmonares, de aspecto indeterminado. Bandas atelectásicas en la língula. Ateromatosis cálcica de la aorta.